Tomografía computada de tórax

Hallazgos:
Árbol traqueo-bronquial principal permeable. Extensos focos de condensación nodulares en ambos campos pulmonares, confluentes y de distribución predominantemente periférica, constituyendo masas, rodeados por opacidades en vidrio esmerilado y asociados a engrosamiento septal difuso, en algunas zonas nodular y del intersticio axial. Engrosamiento pleural focal nodular bilateral hacia el aspecto postero-medial de los lóbulos inferiores. Derrame pleural laminar derecho. No se observa neumotórax. Pericardio sin alteraciones. Corazón de tamaño normal. Grandes vasos mediastínicos de trayecto y calibre normales. Adenopatías mediastínicas de hasta 13 mm en el grupo subaórtico, hiliares bilaterales, de hasta 11 mm a derecha y en el tejido adiposo extrapleural bilateral, todas con centro hipodenso, de aspecto necrótico. Esqueleto torácico sin lesiones traumáticas ni infiltrativas evidentes. Lesiones focales hepáticas hipovasculares múltiples. Adenopatías retroperitoneales. Calcificación de 3,5 mm en el seno renal izquierdo, sin hidronefrosis.

Impresión:
Focos de condensación bilaterales de aspecto neoplásico y signos de linfangitis carcinomatosa. Adenopatías mediastínicas, hiliares y retroperitoneales y lesiones focales hepáticas, compatibles con implantes secundarios. Nefrolitiasis izquierda no obstructiva.